Informe de TC de tórax
Antecedentes: Derrame pleural izquierdo. Obs derrame neoplásico. Síndrome ascítico en estudio. Daño hepático crónico. CA vesical in situ.
Hallazgos: Tráquea y bronquios permeables, de calibre conservado. Nódulo de 4 mm en el lóbulo inferior derecho (imagen 172). Derrame pleural moderado a severo, homogénea, con densidad en rango líquido, sin evidente engrosamiento pleural en los cortes con uso de contraste. No se observan imágenes nodulares en la pleura. Atelectasia pasiva completa del lóbulo inferior izquierdo y la língula. Aorta torácica y tronco de la arteria pulmonar de calibre normales. Corazón de tamaño normal. Linfonodos visibles hiliares y mediastínicas menores de 10 mm. No observo adenopatías paracardíacas o retrocrurales. Linfonodos axilares levemente aumentados de tamaño, de hasta 11 mm. No se identifican lesiones mamarias. Tiroides disminuida de volumen y heterogénea. No observo lesiones óseas.
Impresión diagnóstica: Moderado a severo derrame pleural izquierdo, no específico. Atelectasia pasiva del lóbulo inferior izquierdo y língula. Pequeño nódulo pulmonar derecho naturaleza indeterminada. Linfonodos axilares levemente aumentados de tamaño.